TC de tórax

Hallazgos:
Árbol tráqueo-bronquial principal permeable. Grandes vasos mediastínicos de trayecto normal. La arteria pulmonar mide28 mm Pulmones bien insuflados, sin evidencias de condensación. Persisten sin cambios nódulos indeterminados en segmento anterior del lóbulo superior derecho, en segmento medial del lóbulo medio y en segmento ápicoposterior del lóbulo superior izquierdo. No se observan nuevos nódulos pulmonares. No se observa derrame pleural. Linfonodos mediastínicos menores a 10 mm. Corazón de tamaño normal. Quistes paraespinales bilaterales a nivel de T10 y T11 sin cambios.

Impresión:
Nódulos pulmonares bilaterales, de naturaleza indeterminada sin variación respecto a estudios previos. Quistes radiculares bilaterales.